TC de tórax
Hallazgos: Vía aérea principal permeable. No se observa focos de condensación. Dos pequeños nódulos de 2 y 4 mm en segmento basal anteromedial del lóbulo inferior izquierdo y otro de 2 mm en el segmento basal lateral del LID, sin cambios desde 2013. No han aparecido otros nódulos. No se observa derrame pleural ni neumotórax. Grandes vasos mediastínicos permeables. Arteria subclavia derecha aberrante, como variante anatómica. Corazón de tamaño normal. No se observa derrame pericárdico. Tampoco se observaron adenopatías mediastínicas ni derrame pleural. Sin lesiones óseas de carácter destructivo.
Impresión diagnóstica: Sin evidencia de diseminación secundaria.